Descripción de hallazgos:
Tráquea y bronquios centrales permeables. No se observan lesiones pulmonares endoluminales. Persiste nódulo espiculado adyacente a la pleura mediastínica en el segmento lingular inferior, que no ha cambiado significativamente respecto al control previo y tiene un diámetro de 10 mm. Opacidad alargada del lóbulo inferior derecho, de aproximadamente 9 mm (promedio de sus ejes), de aspecto nodular, ya evidente en estudio previo, y sin variación con respecto a éste. No observo derrame pleural. No observo neumotórax. En el mediastino no hay evidentes adenopatías, la aorta torácica de calibre normal, con calcificación parietal. La arteria pulmonar de calibre normal, ya no son visibles los defectos de llene sugerentes de trombos. La opacidad sugerente de infarto pulmonar actualmente se ve representada por una opacidad lineal de aspecto cicatricial.

Impresión diagnóstica:
Nódulo sospechoso lingular inferior. Nódulo alargado indeterminado en lóbulo inferior derecho, ambos estables en tamaño respecto a control previo de 2 meses atrás, lo que no es significativo por el corto intervalo de tiempo. Enfisema estable. Resolución de tromboembolismo pulmonar.